Descripción de hallazgos:
Tráquea y bronquios principales permeables. Algunas dilataciones bronquiales cilíndricas de predominio en lóbulos inferiores. No se observa imágenes de condensación. Nódulos sólidos en el segmento basal posterior derecho de 6 y 2 mm (imagen 207 e imagen 221 respectivamente) y otro de 3 mm en el segmento basal lateral del lóbulo inferior derecho (imagen 176). Opacidades en banda atelectásicas bibasales y en língula. Corazón de tamaño normal. Calcificaciones en arterias coronarias. El tronco de la arteria pulmonar mide 32 mm. Restantes vasos mediastínicos de calibre y trayecto normales. No se observa derrame pleural ni pericárdico. No se identifica adenopatías mediastínicas. Lesiones osteolíticas en cuerpos vertebrales cervicales y torácicos, en esternón y en huesos de la cintura escapular compatibles con diagnóstico de referencia. Fracturas costales antiguas en 3º y 11º arcos costales derechos y sexto arco costal anterior izquierdo. Lesión insuflativa en el aspecto anterior del 10º arco costal derecho, sin reacción perióstica ni alteraciones de las partes blandas adyacentes. Catéter venoso yugular derecho con extremo distal en vena cava superior. Cálculos vesiculares calcificados.

Impresión diagnóstica:
Nódulos sólidos pulmonares derechos, de aspecto indeterminado. Dilatación del tronco de la arteria pulmonar. Leve dilatación bronquial bilateral. Ateromatosis de arterias coronarias. Lesiones osteolíticas en esqueleto torácico, compatibles con compromiso por mieloma múltiple. Fracturas costales antiguas derechas. Lesión insuflativa del 10º arco costal derecho, inespecífica.